Hallazgos: Vía aérea principal permeable. Extenso vidrio esmerilado y focos de condensación en todos los lóbulos pulmonares, periféricos y peribroncovasculares, con engrosamiento septal liso y del intersticio axial y patrón perilobulillar. No identifico derrame pleural ni neumotórax. Corazón aumentado de tamaño a expensas de cavidades izquierdas. Calcificaciones del plano valvular aórtico y mitral. Grandes vasos mediastínicos de trayecto y calibre normales. Ateromatosis calcificada de la aorta, coronarias y vasos supraaórticos. Adenopatías paratraqueales inferiores izquierdas y subaórticas de hasta 10 mm, de aspecto reactivo. No identifico lesiones óseas en el esqueleto torácico de aspecto agresivo. Tiroides aumentada tamaño no principalmente en relación al lóbulo derecho. Hernia hiatal. Imagen hipodensa en el segmento III hepático de 5 mm. de aspecto quístico. Diminución del grosor del parénquima renal a izquierda.
Impresión diagnóstica: Hallazgos altamente sugerentes de neumonía COVID-19. El compromiso del intersticio axial y periférico puede sugerir edema pulmonar sobregregado. Cardiomegalia a expensas de cavidades izquierdas. Ateromatosis aórtica, coronaria y de vasos supraaórticos. Bocio. Signos de nefropatía crónica.